Informe de TC de tórax

Hallazgos:
Vía aérea principal permeable. Bronquiectasias cilíndricas y quísticas en los segmentos basales del lóbulo inferior derecho. No se observa focos de condensación ni nódulos sospechosos. El lóbulo inferior derecho presenta un patrón de atenuación en mosaico, con disminución del número de estructuras vasculares en las áreas de menor densidad. Leve enfisema paraseptal. Superficies pleurales y pericardio sin alteraciones. Corazón de tamaño normal. Grandes vasos mediastínicos de trayecto y calibre normales. El tronco de la arteria pulmonar mide 23 mm de diámetro. No se identifica adenopatías mediastínicas. Esqueleto óseo visualizado sin lesiones traumáticas ni infiltrativas.

Impresión diagnóstica:
Bronquiectasias y signos de bronquiolitis constrictiva en el lóbulo inferior derecho. Leve enfisema pulmonar.